Informe de TC de tórax
Hallazgos: Estudio realizado sin contraste. Árbol traqueo-bronquial principal permeable. Bandas atelectásicas subsegmentarias bibasales mayor a derecha, donde se aprecia un área de condensación-atelectasia. Nódulo de 5mm en el segmento anterior del LSD de naturaleza indeterminada. Adenopatías cervicales bajas izquierdas de hasta 16mm. No se observan linfonodos mediastínicos aumentados de tamaño. Derrame pleural bilateral, mayor a derecha. No se identifica derrame pericárdico. Corazón de tamaño normal. Esqueleto torácico sin lesiones evidentes. Ateromatosis cálcica de aorta torácica, vasos supra aórticos y coronarias. Las porciones visibles del abdomen muestran el hígado de bordes nodulares, con densidad conservada y una lesión focal hepática hipodensa en el lóbulo derecho de bordes mal definidos que mide aproximadamente 6.6cm. Moderada ascitis. No se observa el riñón derecho. Las porciones visibles del izquierdo presenta múltiples lesiones de aspecto quístico de hasta 2.6 cm. Contenido denso de la vena cava inferior que se extiende hasta la aurícula derecha.
Impresión: Bandas atelectásicas subsegmentarias bibasales mayor a derecha con área de condensación-atelectasia. Derrame pleural bilateral, mayor a derecha. Nódulo de 5mm en el segmento anterior del LSD de naturaleza indeterminada. Adenopatías cervicales izquierdas bajas. Ateromatosis cálcica de aorta torácica, vasos supra aórticos y coronarias. Signos de daño hepático crónico. Lesión focal hepática de naturaleza indeterminada, se sugiere TC con contraste. Moderada ascitis. Signos de trombosis de la vena cava inferior, se sugiere caracterizar con estudio contrastado.